TC DE TÓRAX

HALLAZGOS:
Árbol tráqueo bronquial principal permeable. Pulmones adecuadamente insuflados, sin imágenes de condensación ni nódulos mayores de 6 mm. Leve derrame pleural izquierdo. Corazón de tamaño normal. Grandes vasos mediastínicos de trayecto y calibre normales. Linfonodos paracardíacos bilaterales aumentados de tamaño hasta 9 mm. Esqueleto torácico sin lesiones destructivas.

IMPRESIÓN DIAGNÓSTICA:
Adenopatías paracardíacas bilaterales. Leve derrame pleural izquierdo.